Tomografía computada de tórax

Descripción de hallazgos:
Arbol traqueobronquial principal permeable. La lesión primaria ubicada en segmento posterior del lóbulo superior derecho presenta similares características morfológicas, y en el control actual mide 3,3 x 2,56 cm, lo que presenta una discreta disminución de tamaño. No se observan nódulos pulmonares. En mediastino no se demuestra adenopatías, ya no es visible engrosamiento de la pared posterior del bronquio intermediario. No se observa derrame pleural. No se observa lesiones óseas. Aorta y arteria pulmonar de calibre normal. Corazón de tamaño normal. No hay derrame pericárdico.

Impresión:
Control de neoplasia pulmonar, leve disminución de tamaño respecto a control previo.